Informe de TC de tórax

Descripción de hallazgos:
Tráquea y bronquios principales permeables. Impactaciones mucosas en bronquios subsegmentarios hacia la língula. Nódulo en vidrio esmerilado de 3 mm del segmento superior del lóbulo superior derecho (imagen 183), sin cambios. No han aparecido nuevos nódulos pulmonares ni condensaciones. Superficies pleurales sin alteraciones. Corazón de tamaño normal. Pericardio fino. Grandes vasos mediastínicos de trayecto y calibre normal. Subclavia derecha aberrante, como variante anatómica. No se observan linfonodos mayores de 10 mm. Acuñamiento del cuerpo vertebral de L1, sin cambios.

Impresión:
Sin evidencia de diseminación torácica. Pequeño nódulo pulmonar estable.